Descripción de hallazgos: Aorta de trayecto conservado, sin calcificaciones parietales. Sus medidas por segmento son: Segmento Medida (mm) Anillo valvular aórtico 31 x 25 Porción sinusal 47 x 47 x 42 Unión sino-tubular 44 x 43 Aorta ascendente proximal 44 x 45 Aorta ascendente distal 30 Arco aórtico transverso 29 Arco aórtico distal 28 Istmo 25 Aorta descendente 24 Aorta infradiafragmática 23 Aorta a la altura del tronco celíaco 23 Aorta a la altura de la arteria mesentérica superior 20 Aorta a la altura de las arterias renales 18 Aorta infrarrenal 18 La válvula aórtica impresiona bicúspide funcional. Tronco de la arteria pulmonar de 25 mm de diámetro. Troncos supraaórticos, tronco celíaco, arteria mesentérica superior y arterias renales permeables y de configuración normal en sus orígenes. Corazón de tamaño normal. No se observa adenopatías mediastínicas. Superficies pleurales y pericardio sin alteraciones. Árbol traqueo-bronquial principal permeable. No se observa imágenes de condensación. Opacidades reticulares finas periféricas bibasales, mayores a derecha. Nódulos pulmonares sólidos bilaterales, la mayoría subpleurales, de hasta 6 mm en el segmento basal posterior del LII. Esqueleto torácico sin lesiones infiltrativas. Quistes renales bilaterales.
Impresión diagnóstica: Dilatación de la raíz aórtica y de la aorta ascendente. Nódulos pulmonares bilaterales, de naturaleza indeterminada. Opacidades reticular bibasales, inespecíficas.